Hallazgos: Se obtuvo adecuada opacificación del territorio arterial pulmonar con la inyección de contraste endovenoso. El tronco de la arteria pulmonar se encuentra severamente aumentado de tamaño (34mm), al igual que las ramas intra pulmonares, las que sin embargo se ven permeables evaluado hasta el nivel segmentario, no hay imágenes endoluminales que sugieran presencia de trombos. En parénquima pulmonar no se encontró evidencia de infarto pulmonar. Enfermedad pulmonar difusa caracterizada por áreas de panalización de predominio cortical y en lóbulos inferiores, bronquiolectasias y bronquiectasias por tracción, y un extenso aumento de la densidad del parénquima en (vidrio esmerilado difuso bilateral). Adenopatías mediastínicas pre vasculares, aorto pulmonares para traqueales inferiores y subcarinales. Esófago torácico de características normales. Aorta torácica con ateromatosis mixta de la porción ascendente, sin evidencias de disección ni hematoma mural. Corazón aumentado de tamaño a expensas de cavidades derechas, con una relación ventrículo derecho - ventrículo izquierdo, mayor a 1.
Impresión diagnóstica: Enfermedad pulmonar difusa con abundante fibrosis, patrón consistente con UIP. Extenso aumento de la densidad del parénquima pulmonar no fibrosado, en “vidrio esmerilado”, esto puede representar una infección por germen oportunista o exacerbación aguda de su enfermedad pulmonar difusa de base (fase acelerada). No hay evidencias de tromboembolismo pulmonar actual. Signos de hipertensión pulmonar y sobre carga del ventrículo derecho.